TC DE TÓRAX
HALLAZGOS: Árbol traqueo-bronquial principal permeable. No se observa focos de condensación. No se observan nódulos sospechosos. Trazas enfisema centrolobulillar. No se observa derrame pleural. Corazón de tamaño normal, superficie pericárdica sin alteraciones. Grandes vasos mediastínicos de calibre conservado. No se observan adenopatías mediastínicas. No se observan lesiones óseas destructivas en esqueleto torácico. Cambios degenerativos dorsales. Aumento difuso leve de tamaño de la glándula tiroides.
IMPRESIÓN: Examen sin evidencia de diseminación torácica.